HALLAZGOS:
Árbol traqueo-bronquial principal permeable, con algunas secreciones en el lumen de la tráquea. No se observa condensaciones ni nódulos mayores de 4 mm. Pequeño nódulo calcificado en lóbulo superior izquierdo, benigno. Fino retículo subpleural bilateral basal, sin progresión significativa respecto de examen previo. Líneas parenquimatosas subpleurales bilaterales. Quiste pulmonar basal derecho de 11 mm. Focos de engrosamiento pleural bilaterales, mayores a izquierda, algunos con calcificaciones, los de mayor tamaño miden hasta 22 mm y se ubican en el lóbulo inferior izquierdo. Existe de compromiso de la pleura mediastínica en el lóbulo superior y de la pleura diafragmática a izquierda. Los engrosamientos pleurales no presentan cambios significativos. Corazón de tamaño normal. Calcificaciones coronarias. Grandes vasos mediastínicos de trayecto y calibre normales. Ateromatosis cálcica aórtica y de troncos supraaórticos. En la aorta descendente supradiafragmática se observa una placa hipodensa que protruye hacia el lumen. No se observa linfonodos mediastínicos aumentados de tamaño. Pequeños linfonodos hiliares izquierdos calcificados. Esqueleto torácico sin lesiones traumáticas ni infiltrativas evidentes. Signos de mastectomía izquierda. No se visualiza el lóbulo tiroideo izquierdo, el lóbulo derecho es heterogéneo y presenta algunos nódulos hipodensos. Dilatación de la vía biliar de hasta 10 mm en el colédoco y leve aerobilia. Divertículo duodenal adyacente de 18 mm. Diverticulosis de colon, sin signos de complicación.

IMPRESIÓN DIAGNÓSTICA:
Focos de engrosamiento pleural bilaterales, mayores a izquierda, que, asociados a líneas parenquimatosas y retículo subpleural sugieren enfermedad pleuropulmonar relacionada a asbesto. Ateromatosis cálcica aortocoronaria y de troncos supraaórticos, con placa de aspecto vulnerable en aorta descendente.